Descripción de hallazgos:
Vía aérea principal permeable. Algunas bronquiectasias cilíndricas en los lóbulos inferiores. No se observa focos de condensación delimitados pero ha aparecido algunas opacidades de relleno alveolar pequeñas peribroncovasculares en los lóbulos superiores, especialmente a derecha. Bandas parenquimatosas cicatriciales en los lóbulos inferiores. Nódulo sólido de 6 mm en la língula, sin cambios. Grandes vasos mediastínicos permeables y de calibre conservado. Calcificaciones parietales aórticas. Corazón de tamaño normal, no se observa derrame pericárdico. No se observa derrame pleural. Linfonodos mediastínicos de tamaño normal. Imagen nodular sólida faríngea parcialmente visible en este estudio, concordante con antecedente clínico. No se observa lesiones óseas de carácter agresivo.

Impresión:
Pequeñas opacidades alveolares peribroncovasculares en lóbulos superiores, de aspecto inflamatorio - infeccioso. Bronquiectasias bibasales. Ateromatosis aórtica. Pequeño nódulo pulmonar lingular, sin cambios.